Hallazgos:
Tráquea y bronquios principales permeables. Pulmones adecuadamente insuflados. Pequeños nódulos pulmonares bilaterales de hasta 6 mm, sin cambios significativos. Parénquima pulmonar sin condensaciones ni atelectasias. Linfonodos mediastínicos e hiliares de tamaño normal. Sin lesiones óseas destructivas.

Impresión:
Pequeños nódulos pulmonares bilaterales, sin cambios significativos respecto a examen previo.